Antecedentes: Tumor renal, etapificación, nefrectomía reciente.
Hallazgos: Vía aérea principal permeable. Atelectasia completa del lóbulo inferior derecho, con bronquio lobar permeable. Leve a moderado derrame pleural derecho, sin signos de loculación. Bandas atelectásicas basales izquierdas. Grandes vasos mediastínicos permeables y de calibre normal. Corazón de tamaño normal. Calcificaciones en arterias coronarias. No se observa derrame pericárdico. Tampoco se observaron adenopatías mediastínicas. Linfonodos en cadena mamaria interna derecha, levemente aumentados de tamaño hasta 4 mm.. Escasas burbujas de gas en el mediastino, no se observa colecciones. Lesión ovalada de 70 x 51 mm vascularizada en el 11º espacio intercostal derecho, adyacente al lecho quirúrgico, que desplaza los planos musculares de la pared toracoabdominal y se extiende al retroperitoneo. Destaca una arteria intercostal tortuosa y dilatada que se introduce a la lesión antes descrita. Fracturas costales bilaterales sin desplazamiento significativo de los segmentos óseos. Pequeña hernia hiatal por deslizamiento. Moderada cantidad de líquido y algunas burbuja de gas en la región lumbar derecha, con cambios postquirúrgicos y material de hemostasia en su interior. Algunas burbujas de gas en el plano muscular del hipocondrio derecho.
Impresión diagnóstica: Lesión vascularizada en pared toracoabdominal derecha, adyacente al lecho quirúrgico, que puede corresponder a un hematoma; no es posible descartar sangrado activo en este estudio no angiográfico. Derrame pleural derecho moderado. Atelectasia lobar inferior derecha. Ateromatosis coronaria. Hernia hiatal.